INFORME DE TC DE TÓRAX

HALLAZGOS:
Árbol traqueo-bronquial principal permeable. Marcada elevación del hemidiafragma izquierdo probablemente por parálisis diafragmática, sin cambios. Atelectásicas parciales lingular y del lóbulo inferior izquierdo. Opacidades en vidrio esmerilado en lóbulo superior derecho, parcialmente confluentes, algunas nodulares, de predominio peribroncovascular. Además se observa tenues opacidades en vidrio esmerilado en lóbulo inferior y en los segmentos apicoposterior y anterior del lóbulo superior izquierdos. Superficies pleurales y pericardio sin alteraciones. Corazón de tamaño normal, con desplazamiento a derecha secundario ascenso diafragmático previamente descrito. Grandes vasos mediastínicos de trayecto y calibre normales. No se observan linfonodos mediastínicos aumentados de tamaño. Esqueleto torácico sin lesiones. Aumento de tamaño tiroideo. Mínima hernia hiatal asociada a cambios postquirúrgicos de bypass gástrico no resectivo.

IMPRESIÓN:
Opacidades en vidrio esmerilado bilaterales, que pueden estar en contexto inflamatorio-infeccioso. Ascenso diafragmático izquierdo, posiblemente en contexto de parálisis diafragmática.